Hallazgos:
Se logra buena opacificación de la arteria pulmonar y sus ramas. La evaluación del parénquima pulmonar está limitada por artefacto de movimiento. No se observan defectos de llene en el árbol arterial pulmonar compatibles con trombos. Árbol tráqueo-bronquial principal permeable. En ambos campos pulmonares persisten los nódulos y masas descritos en examen previo, sin cambios significativos. Ha aparecido un extenso foco de condensación de contornos convexos, en el segmento basal posterior y lateral del LII. En su espesor se identifican dos imágenes nodulares, en relación a ramas arteriales pulmonares subsegmentarias, que captan contraste ávidamente en fase arterial, manteniéndose en fase tardía, sugerentes de pseudoaneurismas, el mayor de ellos de 7 mm. Cámaras cardiacas de tamaño conservado, con relación VD/VI < 1. Pericardio sin alteraciones. Grandes vasos mediastínicos sin alteraciones. Tronco de la arteria pulmonar de 29 mm de diámetro. Adenopatías hiliares y subcarinales, de hasta 49 mm, sin cambios. No se observa derrame pleural ni neumotórax. Esqueleto torácico sin lesiones traumáticas ni infiltrativas evidentes. Incidentalmente se observa hematoma subcapsular renal derecho, de 16 mm de espesor, no evidente en examen previo

Impresión:
Examen sin evidencias de tromboembolismo pulmonar. Extenso foco de condensación en el LII, con imágenes sugerentes de pseudoaneurismas en su espesor. Múltiples masas y nódulos pulmonares bilaterales hemorrágicos, asociadas a adenopatías hiliares y mediastínicas, sin cambios significativos respecto a examen previo. Hematoma subcapsular renal derecho, de reciente aparición.